HALLAZGOS:
Dilatación aneurismática de la aorta ascendente, la que mide hasta 5.3cm, sin comprometer la unión sinotubular ni el arco aórtico. No se observa hematoma mural, flap de disección ni ulcera penetrante en la aorta toráxica. La raiz aortica mide: plano valvular: 23 mm., senos de valsalva 39 mm., union sinotubular: 37 mm. Troncos supra-aórticos de trayecto y calibre conservados. Calcificaciones parietales en arco aórtico, tronco braquiocefálico derecho y aorta descendente. Placa de ateroma no calcificada en el nacimiento del tronco braquiocefálico. Calcificaciones valvular aórtica y en menor medida del anillo valvular mitral. Árbol tráqueo-bronquial principal permeable. Pulmones bien insuflados, sin imágenes de condensación. Nódulo sólido de 4mm en segmento anterior del lóbulo superior derecho. No se observa derrame pleural. No se observa linfonodos mediastínicos aumentados de tamaño.

IMPRESIÓN:
Aneurisma de la aorta ascendente, acentuada esclerosis valvular aortica. Ateromatosis calcica aórtica y del tronco braquiocefálico derecho. Nódulo pulmonar de naturaleza indeterminada.